Tomografía computada de tórax

Hallazgos:
Contraste adecuado de la arteria pulmonar y sus ramas, no se identificaron defectos de llenado que sugieran trombos. Tronco arteria pulmonar de 29 mm. Corazón con discreta dilatación de la cavidad derechas. Leve derrame pericárdico. Aorta torácica permeable y de calibre normal. Leve dilatación de la vena cava inferior y venas suprahepáticas. Derrame pleural bilateral leve. Adenopatía paratraqueal superior derecha de 12 mm. Dos sondas enterales, la más fina con extremo distal en el tercio medio del esófago, a la altura de la carina y otra avanzada a abdomen. Traqueostomía, bien posicionada, a 42 mm de la carina. Vía aérea principal permeable. Focos de condensación - atelectasia en las regiones anteriores de los lóbulos superiores, língula y lóbulo medio, que corresponden a las áreas dependientes, también hay otros focos de condensación peribroncovasculares más pequeños en los lóbulos inferiores. Los focos de condensación están rodeadas de vidrio esmerilado parcheado y determinan dilatación bronquial cilíndrica difusa y disminución de volumen del parénquima. Cavidad con gas en su interior periférica en el segmento basal lateral del lóbulo inferior derecho, mide 19 x 32 x 70 mm, está rodeada de parénquima pulmonar y contacta la superficie pleural, sin contenido líquido ni sólido, de pared fina. Otras dos imágenes similares más pequeñas también periféricas en el segmento anterior del lóbulo superior derecho, rodeadas de parénquima. Catéteres centrales periférico derecho, yugular derecho y yugular izquierdo de doble lumen con extremos distales en vena cava superior. No se observan lesiones óseas de carácter agresivo.

Impresión diagnóstica:
Sin evidencias de tromboembolismo pulmonar. Neumonía multifocal, según lo descrito, con algunos signos de organización y lesiones quísticas en el pulmón derecho, inespecíficas, pudieran ser secundarias a barotrauma. Leve dilatación de cavidades cardíacas derechas. Derrame pleural bilateral y derrame pericárdico leves. Adenopatía paratraqueal superior derecha. Sonda enteral con extremo distal en esófago.